TC de tórax

Hallazgos:
Árbol traqueobronquial principal permeable. Engrosamiento bronquial leve difuso. No se observan focos de condensación ni nódulos sospechosos. Atelectasia subsegmentaria en el segmento medial del lóbulo medio asociado a bronquiectasias por tracción, sin cambios. Quistes aislados de aspecto enfisematoso de hasta 11 mm, el mayor en el segmento basal lateral del LII. Superficies pleurales sin alteraciones. No se observa derrame pericárdico. Corazón de tamaño normal. Grandes vasos mediastínicos de calibre y trayecto normales. No se identifican adenopatías mediastínicas ni hiliares. Linfonodo axilar derecho de hasta 11 mm, con hilio graso conservado, sin cambios. No se observan lesiones óseas traumáticas ni infiltrativas evidentes en el esqueleto torácico.

Impresión:
Estudio sin evidencia de diseminación intratorácica del primario conocido. Quistes enfisematosos aislados. Resto sin cambios significativos.